TC de tórax

Hallazgos:
Tráquea y bronquios principales permeables. Cicatrices parenquimatosas con material de sutura en el lóbulo superior derecho, y la língula, en esta última se ha hecho evidente un engrosamiento ovalado con densidad de partes blandas que mide aproximadamente 17 x 8 mm, que no estaba presente en estudio previo. Nódulo del lóbulo superior izquierdo mide 5 mm, versus 4 mm en estudio previo (imagen 43). Nódulo del lóbulo inferior derecho de 18 mm, versus 11 mm en estudio previo (imagen 204). Nódulo del lóbulo inferior derecho de 8 mm, versus 5 mm estudio previo (imagen 208). Otros nódulos de menor tamaño también han experimentado crecimiento. Lesión quística de paredes finas en el lóbulo medio, sin cambios. En el mediastino no observo adenopatías. Corazón y grandes vasos de calibre y trayecto normal. Pleura pericardio sin alteraciones. Reservorio en pared torácica superior izquierda con extremo de catéter en vena cava superior.

Impresión:
Control de neoplasia, con signos sugerentes de progresión, según lo descrito.